INFORME DE TC DE TÓRAX

HALLAZGOS:
TEC grave, febril y deterioro hemodinámico, descartar foco. Se cuenta con tomografía de octubre de 2020. Hallazgos. Vía aérea permeable, secreciones traqueales. Traqueostomía bien posicionada. Derrame pleural laminar derecho y leve izquierdo, sin signos de organización. No se observa neumotórax. No se observa focos de condensación. Atelectasia parcial del lóbulo inferior izquierdo. Nódulo sólido de 4 mm en el segmento medial del lóbulo medio, sin cambios. Catéter yugular derecho con extremo distal en aurícula derecha. Fracturas costales y clavicular a izquierda, con signos de consolidación en evolución. Vasos mediastínicos de calibre normal. Corazón de tamaño normal, calcificaciones parietales aórticas y en arterias coronarias, no se observa derrame pericárdico. No se observaron adenopatías.

IMPRESIÓN DIAGNÓSTICA:
Derrame pleural bilateral mayor a izquierda.